Tomografía computada de tórax
Hallazgos: Cambios postquirúrgicos del parénquima pulmonar periférico de lóbulo medio y lóbulo superior derecho, con material de sutura in situ y dos tubos pleurales cuyos extremos se localizan en espacio pleural posterior derecho y en segmento superior del lóbulo inferior derecho respectivamente. Leve hidroneumotórax con signos de loculación, con discreta menor cuantía del componente líquido. Disminución de tamaño de los dos abscesos pulmonares más periféricos, actualmente mide aproximadamente 20 y 19 mm (previo de 26 y 28 mm) con menor contenido hidroaéreo. El absceso pulmonar más central no presenta cambios significativos de forma ni tamaño. Estabilidad de los nódulos centrolobulillares y nódulos excavados de la língula. Condensación de aspecto neoplásico del segmento superior del lóbulo inferior derecho sin cambios. Bronquiectasia quística del segmento basal lateral del LII estable. Adenopatía hiliar izquierda de 9 mm sin cambios. Corazón de tamaño normal. Se ha agregado discreto derrame pericárdico laminar. Catéter venoso central de inserción periférica sin cambios de posición. Enfisema subcutáneo y cambios edematosos de la pared torácica a derecha. Significativo aumento del neumoperitoneo. Resto sin cambios significativos que consignar.